Descripción de hallazgos: Tráquea y bronquios principales permeables. En el parénquima pulmonar no se observan focos de condensación. Finas opacidades lineales de aspecto hipoventilatorio basal posterior derecho. En el mediastino los grandes vasos presentan configuración y calibre normal. Corazón de tamaño conservado. No se observan lesiones óseas en la pared torácica.
Impresión: Examen sin hallazgos significativos.